TOMOGRAFÍA COMPUTADA DE TÓRAX

DESCRIPCIÓN DE HALLAZGOS:
Vía aérea principal permeable. No se observa imágenes de condensación. Persisten nódulos pulmonares bilaterales de hasta 5 mm, algunos de ellos en vidrio esmerilado, sin variaciones significativas respecto a examen previo. Pequeño engrosamiento pleural basal derecho sin cambios. Nódulos calcificados pulmonares derechos, benignos. No se observa derrame pleural ni neumotórax. Grandes vasos mediastínicos de trayecto y calibre normales. Corazón de tamaño normal. No se observa linfonodos mediastínicos mayores de 10 mm.

IMPRESIÓN:
Pequeños nódulos pulmonares de naturaleza indeterminada sin variaciones significativas respecto a examen previo.